Hallazgos: Raíz aórtica de morfología tricúspide y calibre normal, como variante la arteria CD presenta un origen alto de de unión seno tubular, sin estenosis ni alteraciones del trayecto. Aorta ascendente de calibre normal sin engrosamientos parietales. El arco aórtico es de calibre normal, sin engrosamientos parietales. Ambas arterias subclavias y el segmento visible de las carótidas comunes es permeable, existe leve engrosamiento de la carótida común izquierda, y mínima estenosis proximal de la carótida derecha. Prominencia de ambas arterias mamarias internas, que no ha variado. La aorta torácica descendente persiste difusamente estenótica, con el punto de mayor estrechez a nivel de la unión toracoabdominal, donde alcanza un diámetro de 5 mm, que posteriormente se dilata a 14 mm, el segmento abdominal suprarrenal se observa igualmente estenótico difuso, con calibre de 9 mm, y existe flujo colateral a través del sistema mamaria interna - Hipogástricas. En relación al estudio previo no hay cambios de las zonas de estenosis, ni nuevos segmentos comprometidos. No se evidencia compromiso de la arteria pulmonar las cuales muestran calibre normal y son permeables. El timo se presenta de tamaño y densidad normales para la edad de la paciente, no hay adenopatías hiliares y mediastínicas ni tampoco masas en mediastino.
Impresión diagnóstica: Control de secuelas de vasculitis de grandes vasos con estenosis significativa de la aorta descendente torácica (seudo coartación) y abdominal suprarenal, que no presenta cambios significativos al comparar con estudio precedente.